Informe de TC de tórax

Hallazgos:
Árbol tráqueo-bronquial principal permeable. Grandes vasos mediastínicos de trayecto y calibre normal. Aorta ascendente de 23 mm de diámetro. Aorta descendente de 22 mm de diámetro. Tronco arteria pulmonar de 19 de diámetro. Pulmones bien insuflados, enfisema paraseptal leve en lóbulos superiores. Nódulo de 3 mm en segmento apicoposterior del LSI, sin cambios (img 55). Múltiples opacidades mal definidas centrolobulillares en el pulmón izquierdo, no evidentes en estudio previo. No se observa derrame pleural. No se observan linfonodos mediastínicos aumentados de tamaño. Corazón de tamaño normal. Nódulo tiroídeo izquierdo de centro hipodenso de 13 mm. Unión esófago-yeyuno en región torácica inferior. Dilatación esofágica. Lesión focal hepática hipodensa.

Impresión diagnóstica:
Múltiples opacidades de relleno alveolar en campo izquierdo, sugerentes de un cuadro inflamatorio-infeccioso con patrón de bronconeumonia, se sugiere controlar. Nodulo estable del LSI. Nódulo tiroídeo izquierdo.